TC de tórax

Hallazgos:
Adecuado contraste en arteria pulmonar. No se observan imágenes endoluminales sugerentes de trombos. Arteria pulmonar de calibre conservado. Relación cámaras ventriculares derecha/izquierda menor a 1. Árbol tráqueo-bronquial principal permeable. Dilatacion de la aorta ascendente hasta 4,8 cm de diámetro transverso. Placas de ateroma calcificadas en tronco braquiocefálico, arteria subclavia izquierda y aorta descendente. Pulmones bien insuflados, sin sombras de condensación ni nódulos. Banda atelectásica subsegmentaria en el LSI. No se observa derrame pleural. No se observa linfonodos mediastínicos aumentados de tamaño. Corazón de tamaño normal. Derrame pericárdico laminar. Espondilosis dorsal multisegmentaria.

Impresión:
Examen negativo para TEP. Aneurisma de la aorta ascendente. Ateromatosis calcica de la aorta. Banda atelectasica subsegmentaria. Derrame pericárdico laminar.